Tomografía computada de tórax
Hallazgos: Tráquea y bronquios permeables, de calibre conservado. Parénquima pulmonar de estructura normal, sin focos de condensación ni nódulos sospechosos. No se observa derrame pleural. Grandes vasos de trayecto y calibre normal. Corazón de tamaño normal. Electrodos marcapasos con extremos en aurícula y ventrículo derecho. Pericardio sin alteraciones. Linfonodos hiliares y mediastínicos de tamaño normal. No se observan lesiones óseas destructivas. Quiste en la cola del páncreas de 2,6 cm de diámetro.
Impresión: Examen sin hallazgos sugerentes de una neoplasia pulmonar. Quiste en la cola del páncreas.